Descripción de hallazgos:
Árbol tráqueo-bronquial principal permeable. Mínimo nfisema paraseptal en ambos lóbulos inferiores. Opacidades mal definidas en vidrio esmerilado en el lóbulo inferior izquierdo. No se observa derrame pleural. Linfonodo subcarinal de 11 mm en el eje menor. Linfonodo calcificado hiliar izquierdo. Grandes vasos mediastínicos de trayecto y calibre normal. Calcificaciones parietales aórticas y de las arterias coronarias. Corazón de tamaño normal. Calcificación valvular aórtica. Derrame pericárdico de moderada cuantía, con espesor de 14 mm. Nódulo tiroideo hipodenso de 16 mm. Via venosa yugular com extremo distal en aurícula derecha.

Impresión diagnóstica:
Tenue opacidad en vidrio esmerilado del LII, sugerente de foco inicial de condensación. Derame pericárdico de moderada cuantía. Ateromatosis cálcica aórtica y de las arterias coronarias. Nódulo del lóbulo tiroideo izquierdo.